HALLAZGOS:
Árbol tráqueo-bronquial principal permeable. Campos pulmonares sin imágenes de condensación. Engrosamiento septal periférico y peribronquial, asociado a áreas de vidrio esmerilado en zonas declive de los lobulillos pulmonares, compatibles con edema pulmonar. Algunas imágenes quísticas en segmento anterior del LII de hasta 16mm. Nódulo de 6mm en el segmento superior del LID, adosado a la cisura mayor, con aspecto de un linfonodo. Tronco de la arteria pulmonar de calibre aumentado, mide 35mm, sugerente de hipertensión pulmonar. Aumento de calibre de la aorta ascendente, mide 38mm. Ateromatosis con algunas calcificaciones del arco aórtico y aorta descendente. Calcificación severa de los tres vasos coronarios. No se observa linfonodos mediastínicos aumentados de tamaño. No se observa derrame pleural. Marcapaso con electrodos con extremos en aurícula y ventrículo derechos y rama del seno coronario. Corazón de tamaño aumentado, finas calcificaciones miocardicas.

IMPRESIÓN DIAGNÓSTICA:
Signos tomográficos de edema pulmonar. Dilatación del tronco de la arteria pulmonar, sugerente de hipertensión pulmonar. Ectasia de aorta ascendente. Ateromatosis cálcica aórtica, cardiopatia coronária en fase dilatada.